TC de tórax

Hallazgos:
Opacidades en vidrio esmerilado en ambos pulmones distribuidas preferentemente en los lóbulos superiores. En algunas zonas estas opacidades son más confluentes con aspecto de relleno alveolar. Aquellas zonas más confluentes coinciden con imágenes redondeadas de contenido aéreo y contornos internos bien definidos compatibles con neumatocele. El árbol traqueobronquial principal se observa permeable. No se observan linfonodos mediastínicos aumentados de tamaño. Cámaras cardiacas de tamaño normal. No se observa derrame pleural. No se observa derrame pericárdico. Línea venosa en vena cava superior.

Impresión diagnóstica:
Los hallazgos descritos son compatibles con infección por germen oportunista con formación de neumatoceles.